INFORME DE TC DE TÓRAX

HALLAZGOS:
Adecuado contraste de la arteria pulmonar y ramas principales. No se observa defectos de llene sugerentes de trombos. Aumento de calibre de la arteria pulmonar, mide aproximadamente 40 mm a nivel del tronco. Corazón aumentado de tamaño, con crecimiento de las cavidades derechas, especialmente de la aurícula. Leve derrame pericárdico. Dilatación de vena cava inferior y venas hepáticas. Aorta torácica de calibre normal. Linfonodos mediastínicos aumentados de tamaño hasta 12 mm. Vía aérea principal permeable. No se observa focos de condensación. Múltiples densidades nodulares centrolobulillares en vidrio esmerilado de distribución difusa bilaterales y algunas áreas de vidrio esmerilado confluentes peribroncovasculares. Patrón de atenuación en mosaico pulmonar, con menor número de estructuras vasculares en las áreas de menor densidad. Mínimo engrosamiento septal basal mayor a izquierda. No se observa derrame pleural ni neumotórax.

IMPRESIÓN:
Examen sin evidencias de tromboembolismo pulmonar. Signos de hipertensión pulmonar. Cardiomegalia, con marcado crecimiento de cavidades derechas. Leve derrame pericárdico.